TC de tórax

Antecedentes:
Neoplasia sigmoidea operado. Se compara con estudios previos.

Hallazgos:
Tráquea y bronquios permeables. Parénquima: Sin focos de condensación o nódulos sospechosos. Bandas atelectásicas en la base derecha. Pleural normal. Arteria pulmonar de calibre conservado. Defectos de llene lineales, en la circulación pulmonar compatibles con trombos que estaban presentes en estudios previos. Vía venosa en vena cava superior. Aorta torácica de calibre conservado. Dilatación de arterias bronquiales. Corazón normal. Linfonodos hiliares y mediastínicos sin alteraciones. Esófago normal. Estructura ósea sin lesiones. Pared torácica sin hallazgos.

Impresión diagnóstica:
Sin evidencia de diseminación torácica. Hallazgos compatibles con tromboembolismo pulmonar crónico.